Informe de TC de tórax
Hallazgos: Vía aérea principal permeable. No se observa focos de condensación. Pequeño nódulo de 2 mm en el segmento medial del lóbulo medio (imagen 87). No se observa derrame pleural. Grandes vasos mediastínicos permeables. Corazón de tamaño normal. Linfonodos mediastínicos de tamaño normal. Linfonodo hiliar derecho de 5 mm. Esqueleto torácico sin lesiones destructivas.
Impresión diagnóstica: Pequeño nódulo pulmonar de lóbulo medio de naturaleza indeterminada.